Tomografía computada de tórax

Descripción de hallazgos:
Vía aérea central permeable. No se observa focos de condensación. No se observan nódulos pulmonares. No se observa derrame pleural ni neumotórax. En ambos vasos mediastínicos de trayecto normales. Se observa aumento de diámetro de la aorta ascendente de hasta 48 mm., con extensas placas de ateroma parcialmente calcificadas en su trayecto ascendente, arco descendente y de arterias coronarias. Leve aumento de diámetro del tronco de la arteria pulmonar, este mide hasta 32 mm. Corazón de tamaño normal. No se observa derrame pericárdico. No se observan linfonodos mediastínicos aumentados de tamaño. Nódulo tiroídeo hipodenso de 10 mm.

Impresión:
Examen sin evidencias de diseminación secundaria intratorácica. Dilatación aneurismática de aorta ascendente. Ateromatosis aórtica con placa hipodensa en el cayado, potenciable inestable. Aterosclerosis coronaria. Leve dilatación de la arteria pulmonar. Nódulos tiroídeos, lo que se sugiere estudiar en forma dirigida.